TC de tórax

Descripción de hallazgos:
Árbol tráqueo-bronquial principal permeable. No se observan focos de condensación. No se observan nódulos de aspecto sospechoso. No se identifica derrame pleural. Corazón de tamaño normal. Pericardio sin alteraciones. Grandes vasos mediastínicos de trayecto y calibre conservado. No se observan linfonodos mediastínicos mayores a 10 mm. No se observa lesiones óseas traumáticas ni destructivas del esqueleto torácico.

Impresión diagnóstica:
Examen sin evidencias de diseminación intratorácica de primario conocido.